Tomografía computada de tórax

Hallazgos:
Tronco de la arteria pulmonar permeable y de calibre conservado, así como sus ramas principales, sin imágenes endoluminales sugerentes de trombos. El tronco arterial pulmonar mide 32 mm. Cámaras cardíacas de tamaño conservado, sin trombos. Aorta torácica sin imágenes parietales hiperdensas ni flap de disección, presenta extenso compromiso ateromatoso parcialmente calcificado, con múltiples ulceraciones en las placas ateromatosas, especialmente en la aorta descendente. La aorta ascendente mide aproximadamente 40 mm. Elongación de la aorta descendente, con dilatación del segmento abdominal por sobre el origen de las arterias renales hasta 40 mm. Troncos supraaórticos con placas de ateroma parcialmente calcificadas, destacando una placa hipodensa en el segmento proximal de la arteria subclavia izquierda, que compromete el aproximadamente 80% de diámetro en el lumen. No se observa derrame pericárdico. Calcificaciones coronarias. Linfonodos mediastínicos de tamaño normal. Leve derrame pleural bilateral. Vía aérea principal permeable. No se observa focos de condensación. Atelectasias bibasales. Secuelas de fracturas costales anteriores izquierdas. Leve disminución de altura de cuerpos vertebrales dorsales medios. Dilatación de la vía biliar intrahepática y extrahepática, mide 9 mm a nivel del hepatocolédoco. Riñones de parénquima adelgazado y disminuidos de tamaño, especialmente el izquierdo, con quistes bilaterales de hasta 34 mm a derecha.

Impresión:
Sin evidencias de tromboembolismo pulmonar ni síndrome aórtico agudo. Extensa enfermedad ateromatosa aortocoronaria y de troncos supraaórticos según lo descrito, con aneurisma de aorta abdominal, dilatación de aorta ascendente y estenosis significativa de arteria subclavia izquierda. Leve derrame pleural bilateral. Dilatación de la vía biliar. Signos de nefropatía crónica bilateral y quistes renales bilaterales.